TC de tórax

Hallazgos:
Vía aérea central principal permeable. No se identifican imágenes de condensación ni nódulos pulmonares sospechosos. Pequeño nódulo sólido 4 mm de morfología triangular y adosado a la cisura menor, que puede corresponder un linfonodo intrapulmonar. Trazas de enfisema centroacinar y leve paraseptal. Superficies pleurales y pericardio sin alteraciones. Grandes vasos mediastínicos de calibre y trayecto normal. Tronco de la arteria pulmonar mide 23 mm. Mínima calcificación parietal en arteria subclavia izquierda. Corazón de tamaño normal. Calcificaciones en vasos coronarios. No se identifican adenopatías mediastínicas. Esqueleto torácico sin lesiones infiltrativas evidentes.

Impresión diagnóstica:
Estudio sin evidencias de diseminación torácica de primario conocido. Leve enfisema pulmonar. Ateromatosis de vasos coronarios.